Informe de TC de tórax
Hallazgos: Adecuado contraste a nivel de ambas arterias pulmonares, las que se observan permeables, sin imágenes endoluminales sugerentes de trombos. Dilatación del tronco de la arteria pulmonar, con un diámetro de 34mm. Relación de cámaras ventriculares derecha e izquierda menor a 1. Árbol tráqueo-bronquial principal permeable. Grandes vasos mediastínicos de trayecto normal. Pulmones hipoinsuflados, con atelectasia y condensación de ambos lóbulos inferiores. No se observan nódulos. No se observa derrame pleural. No se observa linfonodos mediastínicos aumentados de tamaño. Corazón de tamaño normal. Bazo aumentado de tamaño. Clips quirúrgicos de colecistectomia. Ascitis leve.
Impresión: Examen negativo para TEP. Atelectasia de ambos lóbulos inferiores. Signos sugerentes de hipertensión pulmonar. Esplenomegalia. Ascitis leve.